Descripción de hallazgos:
Árbol traqueo-bronquial principal permeable. Opacidades en vidrio esmerilado bilaterales, de distribución periférica y peribroncovascular, mayores en las bases. Atelectasias subsegmentarias bibasales. Nódulo subpleural de 4 mm en el segmento superior del LID No se observa derrame pleural. Corazón de tamaño normal. Calcificaciones a nivel del plano valvular aórtico. Grandes vasos mediastínicos de trayecto y calibre normales. Ateromatosis cálcica aórtica y de arterias coronarias. Linfonodos mediastínicos de tamaño conservado. Engrosamiento nodular de las glándulas suprarrenales menor de 2 cm. Fractura consolidada de clavícula derecha.

Impresión:
Opacidades en vidrio esmerilado bilaterales que pueden presentarse en el contexto de un cuadro infeccioso. Considerar infección por germen oportunista. Nódulo pulmonar en el segmento superior del LID de naturaleza indeterminada. Ateromatosis cálcica aórtica y de arterias coronarias. Nódulos suprarrenales bilaterales de naturaleza indeterminada. Se sugiere estudiar en forma dirigida si clínicamente se justifica.